Descripción de hallazgos:
Arbol traqueobronquial permeable. Enfermedad pulmonar difusa fibrosante caracterizada por retículo intralobulillar, bronquiolectasias por tracción y escaso panal. Su distribución es periférica y peribroncovascular, sin un claro gradiente craneo caudal. Existe también imágenes en vidrio esmerilado, las que han disminuido considerablemente. No se visualizan focos de condensación. Quiste subpleural en segmento posterior de lóbulo inferior derecho de 20 mm. Cardiomegalia. Diámetro del tronco de la arteria pulmonar de 33 mm. Calcificaciones parietales de la aorta toráxico. No se observan lesiones óseas traumáticas o destructivas en esqueleto toráxico.

Impresión diagnóstica:
Enfermedad pulmonar difusa fibrosante. La ausencia de gradiente cráneo caudal y el componente peribroncovascular son compatibles con una neumonitis por hipersensibilidad. Disminución del componente en vidrio esmerilado presente en control previo.